Tomografía computada de tórax

Descripción de hallazgos:
Árbol traqueo-bronquial principal permeable. No se identifican imágenes de condensación ni nódulos pulmonares sospechosos. Banda parenquimatosa basal derecha, de aspecto residual. Superficies pleurales y pericardio sin alteraciones. Se ha resuelto el derrame pleural derecho. La vena pulmonar para el lóbulo superior derecho drena hacia la vena cava superior. Restantes grandes vasos mediastínicos de calibre y trayecto conservados. En este estudio no dirigido, ya no se identifican los defectos de llene que comprometían las ramas principales de la arteria pulmonar, interlobar y segmentarias. Corazón de tamaño normal. No se observan linfonodos mediastínicos ni axilares aumentados de tamaño. Esqueleto torácico sin lesiones óseas traumáticas ni destructivas evidentes.

Impresión:
Estudio sin evidencia de diseminación torácica de primario conocido. Signos de repermeabilización del tromboembolismo pulmonar ya conocido. Drenaje venoso anómalo parcial del lóbulo superior derecho.